Hallazgos:
Árbol tráqueo-bronquial principal permeable. Grandes vasos mediastínicos de trayecto y calibre normal, permeables. En el segmento anterior del lóbulo superior izquierdo, se observa una solución de continuidad del parénquima pulmonar, de aspecto fusiforme, que mide 15 x 5.5 mm y que se corresponde al área de laceración. Adyacente a esta, se observan algunas imágenes en vidrio esmerilado, que sugieren actividad inflamatoria.. No se observa derrame pleural ni neumotorax. No se observa linfonodos mediastínicos aumentados de tamaño. Corazón de tamaño normal, sin derrame pericardico. Algunas imágenes de aire en el espesor de los planos blandos del hemitorax izquierdo.

Impresión:
Control de laceración pulmonar, según lo descrito.